TC de tórax

Hallazgos:
Examen técnicamente adecuado, con buena opacificación de la arteria pulmonar y sus ramas. No se observan defectos de llene en el árbol arterial pulmonar compatibles con trombos. Tronco de la arteria pulmonar de 22 mm de diámetro. Cámaras cardiacas de tamaño conservado, con relación VD/VI < 1. Pericardio sin alteraciones. Grandes vasos mediastínicos sin alteraciones. No se observan linfonodos mediastínicos aumentados de tamaño. Árbol traqueo-bronquial principal permeable. Derrame pleural moderado izquierda ilimitada derecha asociado a atelectasias pasivas adyacentes. No se identifican otras imágenes de condensación ni nódulos mayores de 5 mm. Esqueleto torácico sin lesiones traumáticas ni infiltrativas evidentes. Neumoperitoneo asociado a dilatación patológica de asas en porción visible del abdomen.

Impresión diagnóstica:
Examen sin evidencias de tromboembolismo pulmonar. Derrame pleural bilateral, moderado a izquierda y leve a derecha, con atelectasias pasivas asociada.